TC de tórax

Hallazgos. Tráquea y bronquios de calibre normal, permeables. No se identifica lesiones nodulares pulmonares ni áreas de condensación. No hay evidencias de derrame pleural. Corazón de tamaño normal. Arteria pulmonar y aorta de calibre conservado. No se identifica adenopatías en mediastino. Lesión quística de 41 x 31 mm adyacente a la unión gastroesofágica, de pared fina, sin nódulos ni tabiques, tampoco alteraciones del tejido adiposo circundante No se identifica lesiones óseas.

Impresión:
Lesión quística simple en el mediastino visceral, posiblemente quiste de duplicación.